TC de tórax

Descripción de hallazgos:
Aorta torácica de calibre y trayecto conservados en todos sus segmentos. La aorta mide hasta 50mm en su segmento ascendente. En el arco aórtico, luego de la emergencia de la arteria subclavia izquierda, se identifica un flap de disección que se extiende hacia caudal, incluyendo la aorta abdominal, con un trombo endoluminal de bordes irregulares de al menos un 50% del lumen. La aorta torácica descendente es tortuosa. Del lumen verdadero emerge el tronco celiaco, mesentérica superior y la arteria renal derecha. La arteria renal izquierda emerge del lumen falso. Tronco de la arteria pulmonar de 29 mm de diámetro. Corazón globalmente aumentado de tamaño. Prótesis valvular aórtica. Adenopatía paratraqueal inferior derecha de 13mm. Leve derrame pleural izquierdo. Laminar cantidad de líquido pericárdico. Árbol traqueo-bronquial principal permeable. Pulmones adecuadamente insuflados. Áreas de opacidad en vidrio esmerilado peribronquiales parchadas en el lobulo medio. Foco de condensación basal posterior derecho con areas de opacidad en vidrio esmerilado adyacentes y engrosamiento de paredes bornquiales y tapones mucosos. No se identifican nódulos en el parénquima pulmonar mayores a 3mm. Esqueleto torácico sin lesiones. Suturas metálicas esternales. Sutura esternal distal con solución de continuidad. Resto de suturas, continuas. Incidentalmente en los cortes superiores de abdomen se observa colecistolitiasis,

Impresión:
Foco de condensación basal derecho asociado a áreas de opacidad en vidrio esmerilado en lóbulo medio e inferior ipsilaterales. Considerar proceso inflamatorio-infeccioso en evolución. En el diagnostico diferencial, las áreas parchadas de opacidad en vidrio esmerilado del lóbulo medio pueden corresponder a focos de hemorragia alveolar. Valorar en contexto clínico. Disección aórtica Stanford B de aspecto antiguo, con un flap de disección que se extiende hacia la cavidad abdominal. Cardiomegalia asociado a signos de hipertensión pulmonar. Leve derrame pleural izquierdo. Laminar derrame pericárdico.